Informe de TC de tórax
Descripción de hallazgos: El árbol tráqueo bronquial principal se observa permeable. Las estructuras vasculares mediastínicas no presentan alteraciones salvo algunas placas calcificadas en las paredes aórticas y una discreta elongación del tronco arterial braquiocefálico derecho. En mediastino medio se observan algunos linfonodos discretamente aumentados de tamaño, acentuación paratraqueal inferior y pre traqueales. Cámaras cardiacas de tamaño normal. No se observa derrame pericárdico. No se observa derrame pleural. En el segmento basal lateral del lóbulo inferior izquierdo se identifican tres nódulos de aproximadamente 4 mm de diámetro sólidos. No se identifica otros nódulos pulmonares mayores de 3 mm de diámetro.
Impresión: Ateromatosis cálcica aórtica. Pequeños nódulos de naturaleza indeterminada en el lóbulo inferior izquierdo.